Informe de TC de tórax
Descripción de hallazgos: Tráquea y bronquios principales permeables. Nódulo pulmonar solido de 3 mm en el segmento apicoposterior del LSI, sin cambios. No se observan otros nódulos. Vasos mediastínicos de calibre conservado. Corazón de tamaño normal. No se observa derrame pleural ni neumotórax. No se observan linfonodos mediastínicos, hiliares ni parietales aumentados de tamaño. Estructura ósea sin hallazgos relevanres.
Impresión diagnóstica: Pequeño nódulo pulmonar de naturaleza indeterminada, sin variaciones respecto estudio previo.